TOMOGRAFÍA COMPUTADA DE TÓRAX
HALLAZGOS: Aorta y arteria pulmonar de calibre normales. Múltiples adenopatías paratraqueales subaórticas, subcarinales y en ambos hilios pulmonares, las cuales miden hasta 2 cm y presentan densidad homogénea, sin evidenciarse áreas de necrosis. Corazón de tamaño normal, heterogeneidad de la densidad del miocardio, con áreas hipodensas parcheadas. No observo derrame pericárdico. No observo derrame pleural ni neumotórax. Tráquea y bronquios principales permeables. Foco de relleno alveolar de patrón perilobulillar, y pequeños nódulos satélites, en el segmento basal lateral del lóbulo inferior izquierdo. Hay un nódulo de mayor tamaño a nivel del seno costrofrénico izquierdo, que mide 12 mm, que en tomografia computada previa del año 2012, correspondía a un pequeño nódulo subpleural de 4 mm. Nódulo basal posterior, lóbulo inferior izquierdo de 9 mm.
IMPRESIÓN: Adenopatías hiliares y mediastínicas bilaterales, simétricas, asociada a una opacidad pulmonar parenquimatosa y pequeños nódulos satélites con dos nódulos de mayor tamaño en lóbulo inferior izquierdo, sugerente de sarcoidosis con compromiso pulmonar y mediastínico, diagnostico diferencial con cuadro linfoproliferativo. Alteración inespecífica en la densidad del miocardio, en este contexto podría plantear compromiso miocárdico por su enfermedad de base.